Hallazgos: Árbol traqueo-bronquial principal permeable. Regresión del derrame pleural derecho descrito en estudio previo, actualmente se observa derrame pleural laminar. Atelectasias subsegmentarias en los segmentos basal posterior y lateral del LID y engrosamiento pleural irregular en relación a zonas anterioremente comprometidas por el derrame pleural, de aspecto residual. Algunas imágenes de enfisema centrolobulillar bilaterales. Derrame pericárdico leve, sin cambios. Corazón de tamaño normal. Grandes vasos mediastínicos de trayecto y calibre normales. Adenopatías mediastínicas, las de mayor amaño corresponden a adenopatía paratraqueal inferior derecha de 13 mm de diámetro, hiliar izquierda de 11 mm de diámetro y subcarinal de 14 mm de diámetro, que no han variado significativamente respecto a estudio previo. Esqueleto torácico sin lesiones traumáticas ni infiltrativas evidentes. En imágenes de abdomen superior de observan clíps quirúrgicos en relación al lecho vesicular.
Impresión: Significativa disminución del derrame pleural derecho con cambios residuales pleuropulmonares. Derrame pleural laminar derecho. Adenopatías mediastínicas sin cambios respecto a estudio previo. Leve enfisema pulmonar. Leve derrame pericárdico.